Tomografía computada de tórax

Hallazgos:
Árbol traqueo-bronquial principal permeable, con bronquiectasias cilíndricas predominantemente hacia los lóbulos inferiores. No se observa foco de condensación ni nódulos pulmonares de carácter sospechoso. Han aumentado de tamaño las imágenes quísticas pulmonares bilaterales, de predominio en las bases. De Dos de estas imágenes a en los segmentos basales posteriores de los lóbulos inferiores, (imagen 242) presentan contenido sólido nodular no calcificado en su porción declive. Tenue vidrio esmerilado difuso, que impresiona de mayor extensión. Persisten nódulos pulmonares bilaterales parcialmente calcificados, el de mayor tamaño mide 24 mm en el segmento basal posterior del lóbulo inferior derecho, sin variaciones significativas de tamaño, pero con mayor calcificación. No se observa derrame pleural ni neumotórax. Superficie pericárdica sin alteraciones. Corazón de tamaño normal. Grandes vasos mediastínicos de calibre y trayecto normales. No se observa linfonodos mediastínicos aumentados de tamaño. Signos de esófago - entero anastomosis. Esqueleto torácico sin lesiones traumáticas ni infiltrativas evidentes. Reservorio de quimioterapia en región pectoral izquierda, y catéter con extremo distal en vena cava superior.

Impresión diagnóstica:
Control de cáncer gástrico operado, sin evidencias de diseminación torácica. Progresión de los quistes pulmonares bilaterales, dos de ellos en las bases con contenido nodular ¿colonización fúngica?. Nódulos pulmonares bilaterales calcificados, sin variaciones.